Tomografía computada de tórax
Descripción de hallazgos: Árbol tráqueo-bronquial principal permeable. Grandes vasos mediastínicos de trayecto y calibre normal. Pulmones bien insuflados, sin sombras de condensación. Pequeños nódulos calcificados de 2mm en ambos campos pulmonares de aspecto inespecifico. Nódulo de 2mm en el segmento apical del LSD. Nodulo de 1mm en el segmento anterior del LSD. Nodulo de 2 mm en el segmento basal lateral del LII. No se observa derrame pleural. No se observa linfonodos mediastínicos aumentados de tamaño. Corazón de tamaño normal.
Impresión: Pequeños nódulos pulmonares bilaterales de aspecto inespecifico.